Hallazgos:
Vía aérea principal permeable, con leve engrosamiento bronquial y algunos fenómenos de impactación mucosa. Moderado derrame pleural izquierdo asociado a condensación y atelectasia parcial del lóbulo inferior. Opacidades reticulares pulmonares bilaterales de predominio periférico asociadas a bronquiolectasias por tracción. No se observa panalización. Foco de opacidad en vidrio esmerilado en el segmento apical del lóbulo superior derecho, no visible en examen previo, inespecífico. No se observa neumotórax. Grandes vasos mediastínicos de calibre conservado, con algunas placas de ateroma calcificadas parietales aórticas y en troncos supraaórticos, estos últimos elongados. Corazón aumentado de tamaño. Calcificaciones en arterias coronarias. Leve derrame pericárdico. Signos de cirugía de revascularización miocárdica. Linfonodos mediastínicos levemente aumentados de tamaño. Esternotomía dehiscente, con una separación de los segmentos óseos de hasta 11 mm en su porción superior, con focos de osteolisis y burbujas de gas intraóseas. Lo anterior se asocia a una colección líquida y gas en el mediastino anterior, que mide aproximadamente 43 x 47 x 40 mm, extendiéndose en el eje cráneo caudal desde el nivel del manubrio hasta la tercera asa de alambre y a otra colección similar supraesternal en las partes blandas. Solución de continuidad de los planos blandos supraesternales del cuerpo y apófisis xifoides, de una longitud aproximada de 6 cm y otros pequeños focos similares hacia craneal. Alambres de Cerclaje esternales continuos. El ventrículo derecho se encuentra adyacente a la 5ta y 6ta asa de alambre y la aorta ascendente a la 2da y 3ra.

Impresión:
Dehiscencia de esternotomía media con signos de osteomielitis. Colección mediastínica anterior y de las partes blandas supraesternales, con área de solución de continuidad de los planos superficiales según lo descrito. Signos de enfermedad pulmonar difusa con elementos de fibrosis, con patrón de posible UIP. Moderado derrame pleural izquierdo asociado a atelectasia parcial del lóbulo inferior. Cardiomegalia. Leve derrame pericárdico. Ateromatosis cálcica aórtica, de troncos supraaórticos y de arterias coronarias operada.